HALLAZGOS:
Árbol traqueo-bronquial principal permeable. Pulmones adecuadamente insuflados, sin imágenes de condensación ni nódulos sospechosos. Nódulo sólido poligonal de 5 mm adyacente a la cisura mayor derecha (imagen 185) con las características de linfonodos intrapulmonares. Nódulos subpleurales de hasta 4 mm en segmento apical y anterior del LSD, basal lateral del LID y apicoposterior del LSI, sin cambios, y Pequeño nódulo de 3 mm en el segmento basal lateral del lóbulo inferior derecho (imagen 99). Trazas de enfisema centroacinar. Superficies pleurales y pericardio sin alteraciones. Corazón de tamaño normal. Calcificaciones en arterias coronarias. Grandes vasos mediastínicos de trayecto y calibre normales. Placas de ateroma de predominio hipodenso en aorta y troncos supraaórticos, algunas de ellas ulceradas en el arco aórtico y aorta descendente. El origen del tronco arterial braquiocefálico también presenta placa ulcerada, sin cambios. No se observan adenopatías mediastínicas, hiliares ni axilares. Nódulo paracardíaco derecho de 6 mm, sin cambios. Nódulos tiroideo bilaterales, el mayor de 6 mm a izquierda, estables. Pequeña hernia hiatal. Reservorio de quimioterapia en el espesor del tejido celular subcutáneo de la región pectoral izquierda, con extremo distal en vena innominada. Esqueleto torácico sin lesiones traumáticas ni infiltrativas.

IMPRESIÓN DIAGNÓSTICA:
Pequeños nódulos pulmonares bilaterales estables. Placas de ateroma complejas en la pared aórtica y proximales en troncos supraaórticos.